INFORME DE TC DE TÓRAX
DESCRIPCIÓN DE HALLAZGOS: Árbol tráqueo-bronquial principal permeable. Grandes vasos mediastínicos de trayecto y calibre normales. Pulmones bien insuflados, sin imágenes de condensación. Nódulo calcificado, de 4 mm en segmento inferior de la lìngula de aspecto benigno. No se observa derrame pleural. No se observan linfonodos mediastínicos aumentados de tamaño. Corazón de tamaño normal. Dilatación marcada de via biliar extrahepàtica hasta 16 mm en portahepatis. Quistes hepàticos en segmento IV A.
IMPRESIÓN DIAGNÓSTICA: Examen sin hallazgos patológicos pulmonares de importancia. Dilatación de la vìa biliar extrahepàtica..